Descripción de hallazgos:
Árbol tráqueo-bronquial principal permeable. Persisten bronquiectasias cilindricas de LM, lingula y LSD, algunas con impactación mucosa. Opacidades de relleno alveolar multiples, con disminución del volumen pulmonar, ubicadas en los segmentos posterior y anterior del lobulo superior derecho, lingular, superior del lobulo inferior izquierdo , basal lateral del inferior derecho, no evidentes en estudio previo. Grandes vasos mediastínicos de trayecto y calibre normal. Dos nódulos de 2.5 mm de diámetro en el segmento apicoposterior del lobulo superior izquierdo. Nódulo de 2.8 mm de diámetro en el segmento posterior del lobulo superior derecho. Dos nódulos de 2.7 mm de diámetro en el lobulo medio. Nódulo de 2 mm de diámetro en el segmento superior del lobulo inferior izquierdo. Nódulo de 3 mm de diámetro en el segmento basal antero medial del lobulo inferior izquierdo. Imágenes de enfisema centrolobulillar que comprometen fundamentalmente los lobulos superiores. No se observa derrame pleural. Adenopatia aortopulmonar de 10 mm.. Corazón de tamaño normal.

Impresión:
Multiples focos bilaterales de relleno alveolar, no evidentes en estúdio prévio, podian ser de etiologia infecciosa o corresponder a neumonia organizada. Enfisema pulmonar leve y bronquiectasias, estables. Nódulos pulmonares bilaterales estables.